Hallazgos: Se logra adecuado contraste a nivel de arteria pulmonar y ramas segmentarias. No se observan defectos de llene sugerentes de trombos. Arteria pulmonar a nivel de la bifurcación de calibre normal. Cámaras cardiacas de tamaño normal, sin desviación de septo y con relación VD/VI menor a 1. Grandes vasos mediastínicos de trayecto y calibre normal. Como variante anatómica se observa origen de arteria carótida común izquierda en arteria carótida común derecha. Árbol tráqueo-bronquial principal permeable. Pulmones bien insuflados, no se observan imágenes de condensación ni nódulos sospechosos. No se observa derrame pleural. No se observa linfonodos mediastínicos aumentados de tamaño. Marcapasos en región pectoral izquierda con extremo distal de electrodos en aurícula y ventrículo derechos. No se observan lesiones óseas destructivas. Cage intersomatico y elementos de osteosíntesis a nivel de C6-C7. Nódulos supra renales ovalados de 11 mm a der echa y 14 mm a izquierda, de naturaleza indeterminada.
Impresión diagnóstica: Examen sin evidencia de tromboembolismo pulmonar. Nódulos supra renales bilaterales, de naturaleza indtermindada.Se sugiere realizar estudio dirigido.